TC DE TÓRAX

HALLAZGOS:
Aorta torácica de trayecto conservado. No se observan aneurismas, hematomas intramurales agudos, úlcera penetrante o signos de disección. Hay escasas placas ateromatosas calcificadas en la aorta torácica. Medidas de la aorta: Segmento Medida (mm) Anillo valvular aórtico 26 Porción sinusal 40 Unión sino-tubular 36 Aorta ascendente proximal 38 Aorta descendente 29 Tronco de la arteria pulmonar de 34 mm de diámetro, sin imágenes sugerentes de trombo en ramas principales. No es posible evaluar las ramas distales. Corazón de tamaño normal. Calcificaciones en arterias coronarias. Linfonodos mediastínicos e hiliares de tamaño normal. No se observa derrame pleural ni pericárdico. Árbol traqueo-bronquial principal permeable. Pulmones adecuadamente insuflados, sin imágenes de condensación ni nódulos. Esqueleto torácico sin lesiones.

IMPRESIÓN DIAGNÓSTICA:
Aumento del calibre de la arteria pulmonar probablemente en contexto de hipertensión pulmonar. Ateromatosis cálcica aorto-coronaria.